Tomografía computada de tórax

Descripción de hallazgos:
Árbol tráqueo-bronquial principal permeable. Pulmones bien insuflados, sin imágenes de condensación ni nódulos. No se observa derrame pleural. Corazón y vasos del mediastino de calibre y trayecto normales. No hay masas ni nódulos pulmonares. En el mediastino no hay adenopatías, corazón de tamaño normal. Leve dilatación difusa del esófago torácico.

Impresión diagnóstica:
Tubo sin evidencias de masas pulmonares, ni adenopatías mediastínicas. Leve dilatación difusa del esófago torácico en el contexto de su enfermedad de base.